Informe de TC de tórax
Hallazgos: Árbol traqueo-bronquial principal permeable, con leve engrosamiento parietal bronquial difuso. Pulmones adecuadamente insuflados, sin imágenes de condensación. Nódulo sólido de 5 mm en el segmento superior del lóbulo inferior izquierdo (imagen 126), que no estaba presente en estudio de 2011. Bandas parenquimatosas retráctiles asociadas a pequeños nódulos calcificados, biapicales, de aspecto secuelar. Enfisema centroacinar leve de predominio en lóbulos superiores. No se identifica derrame pleural ni neumotórax. Corazón de tamaño normal, sin derrame pericárdico. Prótesis mecánica mitral. Calcificaciones coronarias. Tronco de la arteria pulmonar de 30 mm de diámetro. Aorta torácica de calibre normal, con placas ateromatosas aórticas hipodensas en el arco. Linfonodos mediastínicos y axilares menores de 10 mm. Linfonodo de 4mm en cadena mamaria interna izquierda, sin cambios. Calcificaciones en linfonodos paratraqueales derechos y subcarinales. Esqueleto torácico sin lesiones infiltrativas. Leve acuñamiento anterior de cuerpos vertebrales dorsales T7 y T8. Marcapasos subcutáneo pectoral izquierdo con electrodo en ventrículo derecho. Alambres de esternotomía alineados y continuos. Electrodos epicárdicos abandonados al tórax.
Impresión: Pequeño nódulo pulmonar izquierdo, indeterminado. Enfisema pulmonar. Leve dilatación del tronco de la arteria pulmonar. Ateromatosis coronaria y aórtica. Cambios post reemplazo valvular mitral.